Antecedentes clínicos de Ca gástrico en control. Se dispone de tomografía computada previa del 11 de noviembre del 2018 y del 30 de agosto del 2018 para comparar. Hallazgos. Tráquea y bronquios permeables. Persisten múltiples nódulos pulmonares bilaterales, algunos pericisurales, de hasta 4 mm de los mayores, que no han variado significativamente de tamaño respecto del control previo. No se han agregado nuevas lesiones nodulares pulmonares. Persiste área condensante con mayor compromiso atelectásico en el lóbulo inferior izquierdo. Persiste imagen hipodensa de 24 mm parcialmente calcificada en su espesor, sin cambios Engrosamiento intersticial irregular bibasal, mayor en el lóbulo inferior derecho, que evidencia leve mayor cuantía respecto del control previo. Significativa reducción de tamaño de derrame pleural izquierdo, persistiendo de engrosamiento pleural y mínimo derrame organizado en la actualidad. Corazón con dilatación auricular izquierda, sin variación de tamaño. Calcificaciones coronarias sin variación. La arteria pulmonar es de calibre normal, sin variación de tamaño. Persiste diminución del calibre de arterias para en el lóbulo superior derecho y lóbulo medio. Diminución de calibre segmentarios del bronquio para lóbulo medio y bronquios subsegmentario para ambos lóbulos superiores. Aorta de calibre normal, elongada, con placa ateroma parcialmente calcificada las paredes. Tronco vasculares supraaórticos sin variación. Persiste placa ulcerada en arteria subclavia derecha aberrante, sin cambios. No se ha agregado hematoma perivascular ni flaps de disección. Múltiples adenopatías, algunas parcialmente calcificadas en mediastino y en hilios pulmonares, que no han variado respecto del control previo. No se han agregado nuevas adenopatías. Esófago con moderada cantidad de líquido en su interior. No se han agregado lesiones óseas destructivas. Resto sin variación.
IMPRESIÓN: Nódulos pulmonares bilaterales estables. Leve progresión del compromiso intersticial pulmonar asimétrico bilateral. Resolución parcial del derrame pleural izquierdo. Persiste atelectasia del lóbulo inferior izquierdo con lesión de naturaleza incierta en su espesor, sin cambios. Adenopatías mediastínicas e hiliares, algunas parcialmente calcificadas, sin cambios. Algunos signos de fibrosis mediastínica asociado. Importante ateromatosis aorto coronaria y de tronco vasculares supraaórticos, sin variación.